INFORME DE TC DE TÓRAX

HALLAZGOS:
Tráquea y bronquios principales permeables. Parénquima pulmonar bien expandido, presenta escasas opacidades lineales subpleurales, un nódulo en vidrio esmerilado de 5 mm. en segmento posterior del lóbulo superior izquierdo y otro nódulo de similares características, adyacente al plano de la cisura mayor derecha en el lóbulo medio, de 5 mm., pequeño nódulo calcificado subpleural en el lóbulo medio. Corazón y bazo del mediastino de calibre y trayecto normales. No hay adenopatías. No observo lesiones óseas.

IMPRESIÓN:
Pequeños nódulos pulmonares en vidrio esmerilado, de naturaleza indeterminada.